DESCRIPCIÓN DE HALLAZGOS:
Tráquea y bronquios de calibre normal, permeables. Opacidad por decúbito pulmonar bilateral, sin cambios. No se han agregado lesiones nodulares pulmonares ni áreas de condensación. Atelectasia subsegmentaria lingular sin cambios. No hay evidencias de derrame pleural. Corazón de tamaño normal. No hay evidencias de derrame pericárdico. Arteria pulmonar de calibre conservado. Aorta de calibre y trayecto normales. Vena cava superior permeable. No se han agregado adenopatías en mediastino ni axilares. Persiste imagen de partes blandas lineal paraaórtico izquierdo de 4 mm de espesor, sin variación respecto del control previo. No se han agregado lesiones óseas.

IMPRESIÓN DIAGNÓSTICA:
Control linfoma no Hodgkin. Imagen de partes blandas lineal en el mediastino anterior de aspecto residual que no ha variado respecto del control previo. Resto sin variación.